Tomografía computada de tórax
Hallazgos: Aneurisma sacular de la aorta ascendente, descrito en TC previa, con calcificaciones parietales a nivel del aspecto anterior. Calcificaciones y material de sutura en mediastino superior. El tronco de la arteria pulmonar mide 23 mm. Resto de grandes vasos mediastínicos de trayecto y calibre normales. En relación al espacio retroesternal existe una distancia de 6 mm respecto a estructuras vasculares. Árbol traqueo-bronquial principal permeable. En los segmentos visibles no se observan focos de condensación ni derrame pleural. Pericardio sin alteraciones. Corazón de tamaño normal. No se observan linfonodos mediastínicos aumentados de tamaño, hay algunos calcificados. Esqueleto torácico sin lesiones traumáticas ni destructivas. Alambres de esternotomía.
Impresión diagnóstica: Aneurisma sacular de aorta ascendente con placas de ateroma calcificadas.